TC DE TÓRAX
HALLAZGOS: Se observa material endoluminal correspondiente a trombos que ocupan en forma bilateral a las ramas de la arteria pulmonar. El trombo más proximal cabalga en la bifurcación de la rama izquierda de la arteria pulmonar. El compromiso se extiende a todos los lóbulos, especialmente a los basales. El tronco de la arteria pulmonar con diámetro en rango normal máximo. El corazón de tamaño normal. La relación ventrículo derecho - ventrículo izquierdo es mayor a 1. No hay derrame pericárdico. Pulmones de volumen adecuado . No se observa focos de condensación. No hay derrame pleural, tampoco neumotórax. No hay linfonodos aumentados de tamaño. Pequeñas lesiones osteolíticas en cuerpos vertebrales, menores de 1cm, de aspecto inespecífico.
IMPRESIÓN: Extenso tromboembolismo pulmonar bilateral, asociado a signos de sobrecarga ventricular derecha.